Tomografía computada de tórax
Descripción de hallazgos: Árbol traqueo bronquial principal permeable. Pulmones sin focos de condensación. No se observa nódulos pulmonares de aspecto sospechoso. No se observa derrame pleural. Superficie pleural y pericardio sin alteraciones. Pequeña adherencia pleural basal izquierda. Corazón de tamaño normal. Grandes vasos de tamaño conservado, placas hipodensas en aorta descendente. Linfonodos mediastínicos de tamaño normal. No se observa lesiones infiltrativas en esqueleto torácico. Espondilosis en columna torácica.
Impresión diagnóstica: Examen sin hallazgos de diseminación torácica. Ateromatosis aortica.